TC DE TÓRAX
HALLAZGOS: Árbol traqueo-bronquial principal permeable. Bronquiectasia cilíndrica aislada en el segmento anterior del lóbulo superior izquierdo. Pulmones sin imágenes de condensación ni nódulos pulmonares. Pequeños nódulos sólidos de 2 mm en segmentos medial del LM (imagen 159) y superior del LII (imagen 168), pudieran corresponder a impactaciones mucosas. Superficies pleurales y pericardio sin alteraciones. Corazón de tamaño normal. Grandes vasos mediastínicos de trayecto y calibre normales. Placas de ateroma parcialmente calcificadas en el arco aórtico. No se observa linfonodos mediastínicos aumentados de tamaño. Esqueleto torácico sin lesiones traumáticas ni destructivas. Espondilosis dorsal.
IMPRESIÓN: Examen sin evidencia de diseminación torácica de primario conocido. Ateromatosis aórtica.